Hallazgos: Árbol tráqueo-bronquial principal permeable. No se observan imágenes de condensación ni nódulos. Mínimo enfisema caracterizado por pequeñas bulas aisladas. Corazón de tamaño normal. Calcificaciones valvulares aórticas y arteria coronaria izquierda. Grandes vasos mediastínicos de calibre y trayecto conservado. Placas de ateroma calcificadas en pared aórtica. No se observan linfonodos aumentados de tamaño en el mediastino. Irregularidad del 5° arco costal anterior bilaterales que pudieran tener un origen traumático antiguo. No se observan lesiones óseas destructivas en el esqueleto torácico. No se observa riñón derecho en este estudio, correlacionar con antecedentes. Nódulos tiroideos bilaterales, el de mayor tamaño a izquierda mide 9 mm.
Impresión: Ateromatosis aorto - coronaria. Nódulos tiroídeos bilaterales.